TC de tórax
Descripción de hallazgos: Árbol tráqueo-bronquial principal permeable. Grandes vasos mediastínicos de trayecto y calibre normal. No se observa el lóbulo superior derecho. No se aprecian imágenes de condensación ni nódulos. Los vasos de la base pulmonar derecha se observan tortuosos, comunicado las arterias pulmonares basales con las venas del segmento medial del lóbulo inferior derecho, drenando en forma independiente a la aurícula izquierda. No se observa derrame pleural. Múltiples linfonodos mediastínicos aumentados de tamaño y número paratraqueales superiores e inferiores, paraaórtica derecha, en la región superior con tendencia a formar un conglomerado. Corazón de tamaño normal.
Impresión: Múltiples linfonodos mediastínicos aumentados de tamaño y número. Considerar entre los diagnósticos diferenciales Sd. Linfoproliferativo. Malformación arteriovenosa de la base pulmonar derecha.